TC de tórax

Hallazgos:
Examen técnicamente adecuado, con buena opacificación de la arteria pulmonar y sus ramas. No se observan defectos de llene en el árbol arterial pulmonar compatibles con trombos. Tronco de la arteria pulmonar de 23 mm de diámetro. Cámaras cardiacas de tamaño conservado, con relación VD/VI < 1. Leve cantidad de derrame pericárdico. Grandes vasos mediastínicos sin alteraciones. Calcificaciones en arco aortico y en válvula aortica. Linfonodos paratraqueales inferiores bilaterales de hasta 8 mm, hiliares e interlobares izquierdos de hasta 9 mm, medidos en su eje corto. Traquea y bronquios principales permeables. Extensa atelectasia de los segmentos basales del lóbulo inferior izquierdo asociado a moderado derrame pleural tabicado, hacia su aspecto más distal se observa una loculación con nivel hidroaéreo y la pleura parietal presenta realce con el medio de contraste. Se observan otras bandas atelectásicas en lingula. Algunas imágenes en arbol en brote periféricas en la lingula. En el segmento apical del lóbulo superior izquierdo se observa un nódulo sólido de bordes espiculados, de 10 mm. Nódulo tiroideo izquierda, parcialmente calcificado de 20 mm. Esqueleto torácico sin lesiones traumáticas ni infiltrativas evidentes.

Impresión:
Examen sin evidencias de tromboembolismo pulmonar. Moderado derrame pleural izquierdo loculado, con aspecto de empiema. Atelectasia de los segmentos basales del lóbulo inferior izquierdo. Bandas atelectásicas lingulares. Nódulo pulmonar izquierdo de aspecto sospechoso, en este contexto, descartar origen inflamatorio-infeccioso. Imágenes en árbol en brote en la lingula que pueden tener un origen infeccioso.